Descripción de hallazgos:
Árbol traqueo bronquial principal permeable. Engrosamiento difuso de las paredes bronquiales, de predominio en lóbulos inferiores, con algunos tapones mucosos en los bronquios para el lóbulo inferior derecho. Enfisema paraseptal apical bilateral leve. Dilataciones focales de la vía aérea distal apicales derechas, donde se observa un engrosamiento pleural y algunas calcificaciones, de aspecto cicatricial. No identifico imágenes de condensación. Leve derrame pleural bilateral con atenuación de agua, asociado a atelectasias pasivas parciales de los lóbulos inferiores, mayor a izquierda. Corazón de tamaño aumentado. Pericardio sin alteraciones. Calcificaciones en el plano valvular aórtico. Grandes vasos mediastínicos de trayecto conservado. Leve dilatación del tronco de la arteria pulmonar mide 31 mm. El tronco de la aorta descendente dentro de límites normales, mide 33 mm. Ateromatosis del cayado aórtico y aorta descendente. No se observa linfonodos mediastínicos mayores a 10 mm en su eje menor. Esqueleto torácico sin evidencias de lesiones traumáticas ni destructivas.

Impresión:
Derrame pleural bilateral, mayor a izquierda. Cardiomegalia. Leve aumento del calibre de la arteria pulmonar. Enfisema pulmonar leve. Ateromatosis aórtica.